TC de tórax

Hallazgos:
En el territorio vascular pulmonar se observa un defecto de llene en arteria subsegmentaria basal posterior del lóbulo inferior izquierdo. En el resto del territorio vascular no se observan trombos. El tronco de la arteria pulmonar mide 25 mm. Corazón de tamaño normal. La relación ventrículo derecho-ventrículo izquierdo es menor de 1. Aorta torácica de trayecto y calibre conservado. Tráquea y bronquios permeables. Parénquima pulmonar de estructura normal, sin focos de condensación. No se observan nódulos sospechosos. No se observa derrame pleural.

Impresión diagnóstica:
Hallazgos compatibles con tromboembolismo pulmonar subsegmentario, sin signos de sobrecarga derecha.